Descripción de hallazgos:
Examen técnicamente adecuado, con buena opacificación de la arteria pulmonar y sus ramas. En este control no se identifican defectos de llene sugerentes de tromboembolismo pulmonar. Se ha repermeabilizado el extenso compromiso embólico pulmonar bilateral, que antes comprometía ramas centrales y segmentarias bilaterales. Tronco de la arteria pulmonar de calibre normal, mide 26 mm de diámetro. Adecuada relación VD/VI > 1. Grandes vasos mediastínicos sin alteraciones. No se observan linfonodos mediastínicos aumentados de tamaño. Superficies pleurales y pericardio sin alteraciones. Árbol traqueo-bronquial principal permeable. Pulmones sin imágenes de condensación ni nódulos sospechosos. Esqueleto torácico sin lesiones traumáticas ni infiltrativas evidentes

Impresión diagnóstica:
Estudio sin evidencia de tromboembolismo pulmonar. Se ha repermeabilizado el extenso compromiso embólico visible en estudio previo. Tronco de la arteria pulmonar de calibre normal.